Hallazgos:
Vía aérea principal permeable. No se observan focos de condensación ni nódulos de aspecto sospechoso. No hay derrame pleural ni pericárdico. Corazón de tamaño normal. Dilatación del tronco de la arteria pulmonar, mide 33 mm de diámetro transverso. Restantes grandes vasos del mediastino de calibre normal. Ateromatosis aortocoronaria. No se observan adenopatías mediastínicas. Fractura del arco anterior de las costillas 5 a 9 a izquierda.

Impresión:
Fractura del arco anterior de las costillas 5 a 9 a izquierda. Dilatación del tronco de la arteria pulmonar, puede estar en contexto de hipertensión pulmonar. Ateromatosis aortocoronaria.